Hallazgos: Árbol traqueobronquial principal permeable. Atelectasia cicatricial asociada a bronquiectasias por tracción segmento lateral del lóbulo medio, sin cambios significativos. Pulmones adecuadamente insuflados, sin imágenes de condensación. Los nódulos inferiores a 4 mm descritos no han variado; língula (imagen 138), LM (imagen 200) y LID (imagen 210). No han aparecido nuevos nódulos. Pleuras y pericardio sin alteraciones. Corazón de tamaño normal. Grandes vasos mediastínicos de calibre y trayecto normales. Leve ateromatosis cálcica aortocoronaria. No se observa linfonodos mediastínicos e hiliares mayores a 10 mm. No se observa lesiones óseas destructivas. Cambios degenerativos de columna vertebral. Amarres metálicos de esternotomía indemnes.
Impresión: Control de cáncer de colon operado sin signos de recidiva. Nódulos pulmonares bilaterales, sin cambios. Cicatriz parenquimatosa del lóbulo medio. Ateromatosis aortocoronaria.